TC de tórax

Descripción de hallazgos:
Árbol traqueo-bronquial principal permeable. Han aparecido varios focos de vidrio esmerilado y de condensación nodulares peribroncovasculares centrales y periféricos en todo los lóbulos pulmonares. Nódulo de 4 mm en el segmento basal lateral del lóbulo inferior izquierdo, sin cambios. Ha aparecido un pequeño nódulo también de 4 mm en el segmento apical del lóbulo superior derecho (54). Ha aumentado de tamaño un nódulo del segmento anterior del lóbulo superior derecho en contacto con la pleura, mide 8 y medía 10 mm (imagen 134) y otro de 9 a 11 mm ene le mismo segmento (147). Se ha hecho evidente un nódulo peribroncovascular que determina compresión bronquiolar en el segmento apicoposterior del lóbulo superior derecho izquierdo de 12 mm. Discreto engrosamiento septal y del intersticio axial bilateral, asociado a vidrio esmerilado, pudiera ser congestivo. Superficies pleurales y pericardio sin alteraciones. Corazón de tamaño normal. Calcificación de arterias coronarias. Grandes vasos mediastínicos de trayecto y calibre conservado. Calcificaciones aórticas y vasos supra aórticos. Adenopatías retrotraqueal, subcarinal, hiliar derecha, subaórtica y paraesofágica izquierda no presentes en estudio previo de hasta 15 mm. Aumento de tamaño de adenopatías retrocrurales de 10 a 12 mm en el eje corto y de las adenopatías paratraqueales inferiores derechas con calcificaciones de 13 a 19 mm. Espondilosis dorsal. Esqueleto torácico sin lesiones infiltrativas evidentes. Reservorio de quimioterapia subcutáneo pectoral izquierdo, con extremo de catéter en vena subclavia izquierda. Ginecomastia bilateral.

Impresión diagnóstica:
Nuevos nódulos pulmonares bilaterales y nuevas adenopatías mediastínicas e hiliares derechas. Aumento de tamaño de las adenopatías paratraqueales y retrocrurales derechas y de algunos nódulos pulmonares. Opacidades en vidrio esmerilado y de relleno alveolar peribroncovascular bilaterales, pudieran ser inflamatorias. Ateromatosis aorta coronaria.